Hallazgos:
La aorta torácica presenta calibre normal, aproximadamente 3,7 cm la aorta ascendente y 2,7 la aorta descendente. El segmento ascendente no presenta calcificaciones, hay moderada calcificación del arco y segmento descendente. Gruesas calcificaciones del plano valvular aórtico y mitral, predominando en la mitad inferior de este último. Corazón aumentado de tamaño. Moderado derrame pericárdico, sin evidencias de calcificación. Atelectasia pasiva del lóbulo inferior izquierdo, donde también exhibe un área mal delimitada de aumento de la densidad en vidrio esmerilado, compatible con relleno alveolar parcial. Moderado derrame pleural izquierdo. Tráquea y bronquios centrales permeables, no observo lesiones endoluminales. Nódulo calcificado de 15 mm en el lóbulo superior, y otros nódulos alargados también calcificados densamente en ambos lóbulos superiores.

Impresión:
Ateromatosis cálcica de la aorta torácica de predominio en el arco y segmento descendente. Leve derrame pericárdico, moderado derrame pleural izquierdo. Foco de condensación parcial del LII. Esclerosis valvular aórtica, gruesas calcificaciones del anillo valvular mitral. Múltiples granulomas pulmonares calcificados.